TC de tórax
Antecedentes: Neoplasia testicular. Control. Se compara con tomografía del 11 de agosto de 2017.
Descripción de hallazgos: Tráquea y bronquios permeables. No se observan focos de condensación. Ha disminuido el compromiso intersticial pulmonar al comparar con el estudio anterior y ha evolucionado a leve vidrio esmerilado de predominio basal. No se observan nódulos sospechosos. Pequeña opacidad nodular en la cisura menor con aspecto de un linfonodo intrapulmonar, sin cambios Superficies pleurales sin engrosamientos o derrame. Aorta torácica y arteria pulmonar. Leve dilatación de la arteria pulmonar, mide 30 mm. Vía venosa en vena cava superior Corazón de tamaño normal. No se observan adenopatías hiliares o mediastínicas. Pequeña hernia hiatal por deslizamiento. Estructura ósea sin lesiones destructivas o infiltrativas.
Impresión: Examen sin hallazgos sugerentes de diseminación en el tórax. Disminución del compromiso pulmonar intersticial al comparar con estudio previo.